TC de tórax
Hallazgos: Examen técnicamente adecuado, con buena opacificación de la arteria pulmonar y sus ramas. No se observan defectos de llene en el árbol arterial pulmonar compatibles con trombos. Tronco de la arteria pulmonar de 28 mm de diámetro. Cámaras cardiacas de tamaño conservado, con relación VD/VI < 1. Grandes vasos mediastínicos sin alteraciones. Ateromatosis cálcica aortica. No se observan linfonodos mediastínicos aumentados de tamaño. Derrame pleural bilateral de moderada cuantía . Pericardio sin alteraciones. Árbol traqueo-bronquial principal permeable. Opacidades en vidrio esmerilado peribronquiales en el segmento anterior del lóbulo superior derecho y en menor grado en segmentos basales medial y anterior del lóbulo inferior ipsilateral. No se identifican nódulos mayores de 6 mm. Atelectasias subsegmentarias bibasales de mayor magnitud a izquierda. Múltiples lesiones escleróticas en cuerpos vertebrales torácicos y de arcos costales bilaterales, identificándose lesión destructiva asociada en el 6to arco costal posterior izquierdo.
Impresión diagnóstica: Examen sin evidencias de tromboembolismo pulmonar. Opacidades en vidrio esmerilado peribronquiales en lóbulos superior e inferior derechos, posiblemente en el contexto inflamatorio-infeccioso. Derrame pleural bilateral moderado. Lesiones escleróticas en cuerpos vertebrales y arcos costales bilaterales, con lesión destructiva asociada en 6to arco costal izquierdo, sugerente de implantes secundarios de primario conocido.